TC de tórax
Antecedentes clínicos: Artritis tofosa, ¿séptica?. Sepsis de foco indeterminado.
Hallazgos: Vía aérea principal permeable, con secreciones en el lumen de la tráquea. Atelectasia completa del lóbulo inferior izquierdo. Pequeños focos de relleno alveolar peribroncovasculares en el segmento posterior del lóbulo superior derecho y en el lóbulo inferior derecho. Derrame pleural izquierdo moderado. Grandes vasos mediastínicos de calibre conservado, permeables. Calcificaciones parietales aórticas. Corazón aumentado de tamaño forma global. Calcificaciones coronarias. Mínimo derrame pericárdico. Linfonodos paracardíacos bilaterales de hasta 6 mm. Linfonodos supraclaviculares, axilares y retropectorales aumentados de tamaño hasta 38 mm. Catéteres yugulares bilaterales con extremos en vena cava superior. Engrosamiento sinovial y leve cantidad de líquido en la articulación glenohumeral derecha, con algunas calcificaciones. Calcificaciones gruesas en relación a los tendones del manguito rotador izquierdo. Erosiones en las superficies articulares esternoclaviculares, asociadas a engrosamiento, realce y aumento de volumen sinovial y de las partes blandas adyacentes. También se observa estos mismos hallazgos en la articulación manubrioesternal. Engrosamiento sinovial de articulación condroesternal izquierda a nivel de la apófisis xifoides. Imágenes osteolíticas en los cuerpos vertebrales cervicales inferiores, que se encuentran fusionados. No se observa de fracturas Sonda enteral avanzada a estómago. Vesícula biliar sobre distendida, con algunos signos de edema perivesicular, posiblemente en contexto de sepsis.
Impresión diagnóstica: Focos de relleno alveolar pulmonares derechos de aspecto inflamatorio - infeccioso. Derrame pleural izquierdo moderado. Atelectasia lobar inferior izquierda. Adenopatías axilares y paracardíacas bilaterales. Hallazgos compatibles con artropatía inflamatoria multifocal, según lo descrito.